TOMOGRAFÍA COMPUTADA DE TÓRAX
HALLAZGOS: Árbol tráqueo-bronquial principal permeable. Grandes vasos mediastínicos de trayecto y calibre normal. Pulmones bien insuflados, sin focos de condensación. Se observan dos pequeños nódulos de 5 y 3mm en el segmento anterior del lóbulo superior izquierdo. Moderado derrame pleural izquierdo, sin nódulos ni tabiques, asociado a fenómenos de atelectasia pasiva del parénquima pulmonar adyacente. No se observa linfonodos mediastínicos aumentados de tamaño. Corazón de tamaño normal.
IMPRESIÓN: Moderado derrame pleural izquierdo, asociado a fenómenos de atelectasia pasiva del parénquima pulmonar adyacente. Pequeños nódulos pulmonares de aspecto indeterminado en lóbulo superior izquierdo.